Hallazgos: Árbol tráqueo-bronquial principal permeable. Pulmones bien insuflados, sin sombras de condensación ni nódulos. No se observa derrame pleural. Grandes vasos mediastínicos de trayecto y calibre normal. Corazón de tamaño normal, no hay derrame pericàrdico No se observa linfonodos mediastínicos aumentados de tamaño.
Impresión diagnóstica: Examen sin hallazgos patológicos.